Descripción de hallazgos:
Pulmones regularmente insuflados, con artefacto de movimiento. Arbol tráqueo bronquial principal permeable. Opacidades peribronquiales en vidrio esmerilado en ambos lóbulos superiores. Atelectasia parcial del lóbulo medio sin signos de obstrucción bronquial. Bandas atelectásicas bibasales. Mínimo derrame pleural derecho y condensación subpleural basal posterior. Corazón de tamaño normal, con múltiples calcificaciones parietales a nivel de las arterias coronarias. Aorta torácica elongada, con múltiples placas ateromatosas calcificadas que se extienden hacia los vasos supraaórticos. Tronco de la pulmonar de calibre normal, mide 29 mm. Calcificación de linfonodos mediastínicos se hiliares derechos. Múltiples fracturas costales en los arcos posteriores a derecha e izquierda, sin cambios respecto al examen previo. Espondilosis dorsal con acuñamiento de los cuerpos dorsales bajos.

Impresión diagnóstica:
Atelectasia parcial del lóbulo medio y basal en el lóbulo inferior derecho. Pequeño derrame pleural derecho. Ateromatosis aórtica, de vasos supraaórticos y de arterias coronarias. Fracturas costales bilaterales, descritas previamente.